Tomografía computada de tórax

Hallazgos:
Vía aérea principal permeable. No se observa focos de condensación. Los pequeños nódulos pulmonares bilaterales antes descritos no han variado de tamaño (imágenes 37, 43, 67, 69, 94 y 50). No han aparecido nuevos nódulos. No se observa derrame pleural. Grandes vasos mediastínicos de calibre normal. Corazón de tamaño normal. No se observa adenopatías mediastínicas. Presencia de tejido tímico en mediastino anterior. No se observan lesiones óseas traumáticas. Persisten sin cambios las imágenes hipodensas del esqueleto torácico.

Impresión:
Sin variaciones significativas.